TC DE TÓRAX
DESCRIPCIÓN DE HALLAZGOS: Árbol traqueo-bronquial principal permeable. Pulmones adecuadamente insuflados, sin imágenes de condensación ni nódulos. Atelectasias subsegmentarias bibasales. No se observa derrame pleural, tampoco pericárdico. Corazón de tamaño normal. Grandes vasos mediastínicos de trayecto y calibre normales. Ateromatosis aórtica No se observan linfonodos mediastínicos aumentados de tamaño. Cambios degenerativos multisegmentarios de la columna dorsolumbar. Fractura del arco posterior del sexto arco costal derecho, parcialmente desplazado, sin signos de consolidación.
IMPRESIÓN: Fractura levemente desplazada del sexto arco costal posterior derecho. Ateromatosis aórtica.